Informe de TC de tórax

Descripción de hallazgos:
Examen técnicamente adecuado, con buena opacificación de la arteria pulmonar y sus ramas. No se observan defectos de llene en el árbol arterial pulmonar compatibles con trombos. Tronco de la arteria pulmonar de 28 mm de diámetro. Cámaras cardiacas de tamaño conservado, con relación VD/VI < 1. Prominencia trabecular del ventrículo derecho. Esclerosis cálcica de la válvula mitral. Grandes vasos mediastínicos sin alteraciones. Placas calcificadas marginales de aorta ascendente, arco aórtico y descendente. Adenopatía para-aórtica de 12mm de eje menor. Leve derrame pleural bilateral. Pericardio sin alteraciones. Árbol traqueo-bronquial principal permeable. Pulmones adecuadamente insuflados. Mosaico de perfusión., con áreas que presentan prominencia de arteriolas subsegmentarias. Opacidad en vidrio esmerilado basal lateral derecho, inespecífico. Nódulo parcialmente calcificado , con área con opacidad en vidrio esmerilado, lingular, de 5mm. Nódulo calcificado en el segmento anterior del lóbulo superior derecho de 4mm (imagen 112). Atelectasias bibasales. Esqueleto torácico sin lesiones infiltrativas evidentes.

Impresión diagnóstica:
Examen sin evidencias de tromboembolismo pulmonar. Signos de congestión pulmonar leve Mosaico de perfusión., con áreas que presentan prominencia de arteriolas subsegmentarias. Puede estar en contexto de hipertensión pulmonar Nódulo lingular, de naturaleza indeterminada. Se sugiere controlar. Leve derrame pleural bilateral. Ateromatosis aórtica. Adenopatía para-aórtica.